Tomografía computada de tórax

Hallazgos:
Adecuado contraste de la arteria pulmonar y sus ramas principales. No se observa defectos de llene sugerentes de trombos. Tronco arterial pulmonar de calibre normal. Aumento de tamaño cardíaco a expensas de las cámaras derechas. No se observa derrame pericárdico. Calcificaciones en arterias coronarias. Aorta torácica de calibre normal, permeable. Linfonodos mediastínicos aumentados de tamaño hasta 12 mm en la región subcarinal. No se observa derrame pleural. Vía aérea principal permeable, con secreciones en la tráquea. Extensa fibrosis pulmonar ya conocida, con mayor compromiso de los lóbulos inferiores, caracterizada por panalización, bronquiectasias por tracción y retículo de predominio periférico, de similar extensión en examen previo. No se observa focos de condensación ni nódulos sospechosos. Secuelas de fracturas costales bilaterales.

Impresión:
Sin evidencias de tromboembolismo pulmonar. Cardiomegalia, a expensas de cámaras derechas. Enfermedad pulmonar difusa fibrosante, con patrón compatible con UIP. Adenopatías mediastínicas. Ateromatosis coronaria.